TOMOGRAFÍA COMPUTADA DE TÓRAX

HALLAZGOS:
Tráquea y bronquios principales permeables. Pulmones insuflados, sin imágenes de consolidación o áreas contusas. Fina banda atelectásica en el lóbulo inferior izquierdo. El estudio con ventana ósea muestra fracturas de los arcos laterales de la tercera a octavo arcos costales y del quinto al octavo presentan además fractura de su arco anterior, fractura de la tercera costilla derecha. Fractura de curso oblicuo no desplazada del tercio inferior del cuerpo del esternón. Corazón y vasos del mediastino de calibre y trayecto normales. No observo derrame pleural. Derrame pericárdico laminar.

IMPRESIÓN:
Múltiples fracturas costales, mayor a izquierda. Fractura del cuerpo del esternón.